DESCRIPCIÓN DE HALLAZGOS:
Examen técnicamente adecuado, con buena opacificación de aorta. La que se identifica de trayecto y calibre conservado, sin defectos de llene, ni imágenes sugerentes de disección. No se identifican engrosamientos parietales, imágenes de hematoma, ni realce mural patológico. Disminuye su calibre progresivamente a distal sin dilataciones focales. Mide 27 mm de diámetro en la unión sinotubular. Hacia distal mide 32, 28 y 23 mm de diámetro en aorta ascendente, arco aórtico y aorta descendente respectivamente. Adecuada opacificación de la arteria pulmonar y sus ramas. No se observan defectos de llene en el árbol arterial pulmonar compatibles con trombos. Tronco de la arteria pulmonar de 22 mm de diámetro. Cámaras cardiacas de tamaño conservado, con relación VD/VI < 1. Válvula aórtica tricúspide. Grandes vasos mediastínicos sin alteraciones. Como variante anatómica se identifica un origen común del tronco braquiocefálico y de la arteria carótida común izquierda. No se observan linfonodos mediastínicos aumentados de tamaño. Superficies pleurales y pericardio sin alteraciones. Árbol traquebronquial principal permeable. Pulmones adecuadamente insuflados, sin imágenes de condensación ni nódulos mayores a 6 mm. Esqueleto torácico sin lesiones.

IMPRESIÓN DIAGNÓSTICA:
Examen sin hallazgos sugerentes de síndrome aórtico agudo.